Tomografía computada de tórax

Antecedentes clínicos:
Cuadro viral hace 2 semanas. Expectoración sanguinolenta. Tabaquismo.

Descripción de hallazgos:
Tráquea y bronquios permeables. Engrosamiento bronquial bilateral. Parénquima pulmonar sin focos de condensación ni nódulos sospechosos. Enfisema pulmonar de predominio paraseptal en las regiones superiores, con bullas de hasta 14 mm.. Superficies pleurales normales, sin derrame. Aorta torácica y arteria pulmonar de calibre normal. Corazón de tamaño normal. No se observan adenopatías hiliares o mediastínicas. Linfonodos cervicales inferiores y axilares normales. Estructura ósea sin lesiones.

Impresión:
Signos inflamatorios bronquiales. Enfisema pulmonar.